TC de tórax

Hallazgos:
Tráquea y bronquios permeables, de calibre normal. Parénquima pulmonar de estructura conservada, sin focos de condensación ni nódulos mayores de 3 mm. No se observa derrame pleural. La aorta descendente mide 29 mm. y la aorta descendente 27 mm. El tronco de la arteria pulmonar principal mide 24 mm. Corazón de tamaño normal. Morfología de ambos ventrículos conservada. Pericardio sin calcificaciones, aumentos de grosor o derrame. No se observan masas ni adenopatías en el mediastino. Linfonodos hiliares normales. Leve arterioesclerosis aórtica. No se observan hallazgos sugerentes de trombosis venosa.

Impresión diagnóstica:
Arterioesclerosis aórtica. No se observan hallazgos sugerentes de pericarditis constrictiva u obstrucción al retorno venoso sistémico.